Hallazgos:
Vía aérea principal permeable. No se observa focos de condensación ni nódulos pulmonares de carácter sospechoso. Retículo subpleural bilateral, en los lóbulos superiores, asociado a mínimo engrosamiento pleuroparenquimatoso y en los lóbulos inferiores a algunas opacidades en vidrio esmerilado, con aisladas bronquiolectasias por tracción y sin panalización, compromiso que impresiona menor al 20% del parénquima pulmonar. No se observa derrame pleural. Grandes vasos mediastínicos de calibre normal. Algunas calcificaciones en aorta y origen de troncos supraaórticos. Corazón tamaño normal. Calcificación en arterias coronarias. No se observa derrame pericárdico. Dilatación esofágica, con contenido hipodenso. Sin lesiones óseas de carácter agresivo. Calcificaciones densas mamarias bilaterales.

Impresión:
Signos de enfermedad pulmonar intersticial difusa, con patrón indeterminado, posiblemente en contexto de enfermedad de base. Dilatación esofágica. Ateromatosis aortocoronaria.